Informe de TC de tórax

Hallazgos:
Árbol traqueo-bronquial principal permeable. No se observa imágenes de condensación ni nódulos de carácter sospechoso. En relación al quinto espacio intercostal derecho anterior tejido adiposo extrapleural prominente, asociado a una fina banda atelectásica en el segmento lateral del lóbulo medio, sin significado patológico y que pueden corresponder a la imagen nodular sobreproyectada en la radiografía de tórax frontal. No se observa derrame pleural. Superficie pleural lisa. Pericardio sin alteraciones. Corazón de tamaño normal. Grandes vasos mediastínicos de trayecto y calibre normales. No se observa linfonodos mediastínicos aumentados de tamaño. Esqueleto torácico sin lesiones traumáticas ni infiltrativas evidentes. Esclerosis parcial del cuerpo vertebral de L2, que puede ser de origen degenerativo. Nódulo hipodensos hepáticos de hasta 19 mm en el segmento VI y exofítico en el riñón izquierdo de 43 mm, de aspecto quístico.

Impresión diagnóstica:
Tomografía computada de tórax sin hallazgos de significado patológico.